Hallazgos: Importante derrame pleural bilateral, con atelectasia de los lóbulos inferiores y de los segmentos posteriores de los lóbulos superiores. Árbol traqueo-bronquial principal permeable. Tubo endotraqueal en posición baja, con su extremo a 7 mm de la carina. Porciones expandidas de ambos pulmones sin imágenes de condensación. Corazón de tamaño normal. No se observa derrame pericárdico. Tronco de la arteria pulmonar de 34 mm de diámetro. Catéter venoso central subclavio derecho con su extremo en la aurícula derecha. Linfonodos mediastínicos paratraqueales derechos de hasta 17 mm, subcarinales de hasta 14 mm y paraesofagicos de hasta 15 mm. Esqueleto torácico sin lesiones.
Impresión: Importante derrame pleural bilateral, con atelectasia de los lóbulos inferiores y de los segmentos posteriores de los lóbulos superiores. Signos de hipertensión pulmonar. Adenopatías mediastínicas paratraqueales derechas, subcarinales y paraesofágicas.